Informe de TC de tórax
Hallazgos: Árbol traqueo bronquial principal permeable. Estructuras vasculares mediastínicas de trayecto y calibre normal. No se observa defectos de llene sugerente de trombos, en ramas de la arteria pulmonar hasta el nivel segmentario. No se observa focos de condensación. Nódulo periférico de 4.5 mm de diámetro en el lóbulo medio. Nódulo calcificado de 4 mm de diámetro periférico, en el segmento basal lateral del lóbulo inferior izquierdo.